DESCRIPCIÓN DE HALLAZGOS:
Vía venosa yugular derecha con extremo distal en aurícula derecha. Dos sondas naso enterales con extremo distal en abdomen. Tubo traqueal con extremo distal a 2,8cm de la carina. Árbol tráqueo-bronquial principal permeable. Grandes vasos mediastínicos de trayecto normal. Tronco de la arteria pulmonar mide 29mm. Signos de trombosis parcial del la vena braquiocefálica izquierda. Pulmones poco insuflados. Foco de condensación que compromete el lóbulo inferior derecho, similar a examen previo. Ha aparecido foco que condensación izquierdo, que compromete todo el lóbulo inferior izquierdo, con algunas imágenes en vidrio esmerilado en el lóbulo superior. Derrame pleural izquierdo, con áreas de mayor densidad hacia el aspecto anterior y bordes convexos, persiste con realce de la pleura adyacente, de similar cuantía a examen previo. No se observa linfonodos mediastínicos aumentados de tamaño. Corazón sin cambios. Moderado derrame pericárdico con algunas calcificaciones parietales, sin cambios respecto a estudio anterior. Alambres de cerclaje de esternotomía. Colelitiasis.

IMPRESIÓN DIAGNÓSTICA:
Condensación con atelectasia derecha sin cambios. Aparición de extenso foco de condensación a izquierda. Derrame pleural derecho que por sus características podría corresponder a un derrame complicado, sin embargo no ha variado al comparar con exámenes previos. Derrame pericárdico sin cambios significativos. Trombosis parcial del tronco braquiocefálico izquierdo